Hallazgos: Vía aérea central permeable. Nódulos bilaterales de morfología poligonal, con aspecto de linfonodos intrapulmonares, de similares características, los de mayor tamaño en segmento anterior del LSI (imagen 155) de 5 mm y en segmento basal posterior del LII (imagen 250) de 4 mm, estables. No han aparecido nuevos nódulos ni focos de condensación. Superficies pleurales y pericardio sin alteraciones. Corazón de tamaño normal. Grandes vasos mediastínicos de calibre y trayecto conservados. No se observa adenopatías mediastínicas. Tampoco se identifica lesiones óseas de aspecto agresivo.
Impresión: Sin evidencia de diseminación torácica.